Antecedentes:
Mieloma múltiple en en tratamiento con quimioterapia. Neutropenia febril.

Hallazgos:
Tráquea y bronquios permeables. Engrosamiento bronquial en los lóbulos inferiores. Numerosas opacidades en vidrio esmerilado de distribución peribronquial en el pulmón derecho y en menor proporción en el lóbulo inferior izquierdo. Condensación basal anterior derecha. Atelectasias subsegmentarias en ambas regiones basales, mayor derecha. Superficies pleurales normales, sin derrame. Aorta torácica de trayecto y calibre conservado. El tronco de la arteria pulmonar mide 30 mm. Corazón de tamaño normal. No se observan adenopatías hiliares o mediastínicas. Estructura ósea con un compromiso de aspecto lítico difuso. Fractura por aplastamiento de T8, T10 y la plataforma superior de T11.

Impresión:
Condensación basal derecha y opacidades en vidrio esmerilado peribronquiales compatible con un compromiso infeccioso. Banda atelectásicas subsegmentarias basales bilaterales.